Hallazgos: Árbol traqueo-bronquial principal permeable. Pulmones adecuadamente insuflados, sin imágenes de condensación. Nódulos subpleurales de 3 mm en LII (imágenes 229 y 254), posiblemente linfonodos. Superficies pleurales y pericardio sin alteraciones. Corazón de tamaño normal. Grandes vasos mediastínicos de trayecto y calibre normales. No se observan linfonodos mediastínicos aumentados de tamaño. Esqueleto torácico sin lesiones traumáticas ni infiltrativas evidentes.
Impresión: Sin evidencia de una lesión traumática intratorácica. Pequeños nódulos pulmonares sugerentes de linfonodos.